Descripción de hallazgos: Examen realizado en espiración y con artefactos de movimiento respiratorio que limitan parcialmente la evaluación. Árbol traqueo-bronquial principal permeable. Leve engrosamiento bronquial. Engrosamiento septal difuso, más evidente en las regiones medias y hacía anterior, de contorno liso y bien definido. Extensas opacidades en vidrio esmerilado difusas bilaterales, de predominio hacia los lóbulos superiores. Condensación en el segmento basal medial del lóbulo inferior derecho. Atelectasia pasiva de los lóbulos inferiores, mayor a izquierda. Moderado derrame pleural bilateral con componente cisural, de densidad liquida, sin signos de loculación. Corazón aumentado de tamaño de predominio auricular. Aorta de trayecto y calibre normal. Arteria pulmonar aumentada de calibre, mide 34 mm. Ateromatosis cálcica aortica, troncos supraaorticos y de las arterias coronarias. No se observan linfonodos mediastínicos aumentados de tamaño. Esqueleto torácico sin evidencias de lesión traumática ni destructiva. En las imágenes del hemiabdomen superior se identifican signos de daño hepático crónico e hipertensión portal Colelitiasis. Cuerpo extraño metálico pectoral derecho.
Impresión diagnóstica: Cardiomegalia. Signos de edema pulmonar. Moderado derrame pleural bilateral. Las opacidades en vidrio esmerilado posiblemente están en el contexto del edema y son inespecíficas para neumonia covid. Ateromatosis cálcica aórtica, troncos supraorticos y arterias coronarias. Signos daño hepático crónico e hipertensión portal. Colelitiasis.